TOMOGRAFÍA COMPUTADA DE TÓRAX
HALLAZGOS: Árbol traqueobronquial principal permeable. Se identifican múltiples focos de condensación y áreas de vidrio esmerilado, de distribución predominantemente periférica y que comprometen todos los lóbulos pulmonares, con mayor afectación de los lóbulos inferiores. Escaso derrame bilateral, mayor a derecha. Superficie pericardio sin alteraciones. Corazón de tamaño normal. Ateromatosis aórtica. Grandes vasos mediastínicos de trayecto de calibre normal. No se identifican linfonodos mediastínicos mayores de 10 mm. No se observan lesiones óseas de aspecto agresivo. Secuela de fractura del octavo arco costal izquierdo.
IMPRESIÓN DIAGNÓSTICA: Neumonía multifocal, con patrón sugerente de COVID-19. Leve derrame bilateral, mayor a derecha. Ateromatosis aórtica.